Informe de TC de tórax
Antecedentes: Sospecha de disección aórtica.
Hallazgos: Aorta torácica permeable y de calibre normal en todos los segmentos evaluados. No se observa flap de disección, hematoma intramural ni cambios inflamatorios perivasculares. Troncos supraaórticos, tronco celíaco, arteria mesentérica superior y arterias renales permeables y de calibre normal en sus orígenes. El tronco arterial pulmonar mide 28 mm, no presenta trombos en sus ramas principales. Corazón aumentado de tamaño, por dilatación de las cámaras izquierdas. No se observa derrame pericárdico. Calcificaciones en arterias coronarias. No se observa adenopatías ni derrame pleural. Vía aérea principal permeable. No se observa focos de condensación ni nódulos pulmonares de carácter sospechoso. Deformidad de la caja torácica por incurvación escoliótica de convexidad derecha de columna dorsal superior, con hemivértebras, fusión de cuerpos vertebrales y quinta costilla derecha hipoplásica.
Impresión: Sin evidencia de síndrome aórtico agudo. Dilatación de cámaras cardíacas izquierdas. Ateromatosis coronaria.